TC de tórax
Hallazgos: Vía aérea principal permeable. No se observan imágenes de condensación. Nódulo pulmonar de 3 mm en el segmento apical del lóbulo superior derecho. No se observa derrame pleural ni neumotórax. Pequeñas calcificaciones pleurales basales izquierdas, inespecíficas. Grandes vasos mediastínicos de calibre conservado, con placas de ateroma parietales calcificadas aórticas. Corazón de tamaño normal. Linfonodos mediastínicos de tamaño normal. Linfonodo hiliar derecho de 4 mm. Aumento de tamaño de la glándula tiroides, con algunas imágenes nodulares hipodensas de hasta 8 mm. Nódulo suprarrenal izquierdo de 16 mm.
Impresión diagnóstica: Pequeño nódulo pulmonar derecho de naturaleza indeterminada. Bocio nodular. Ateromatosis cálcica aórtica.